Hallazgos: Árbol traqueo-bronquial principal permeable. Han aparecido numerosos nuevos nódulos pulmonares bilaterales de entre 8 y 18 mm (imágenes 66, 188, 204, 249, 254, 261,266), con uno de ellos en el segmento apicoposterior de lóbulo superior izquierdo que se margina parcialmente por vidrio esmerilado (imagen 66), Los restantes nódulos que se controlan, en el segmento anteromedial del lóbulo inferior izquierdo (imagen 262), y dos en el segmento basal anterior del lóbulo inferior derecho (imagen 213 e imagen 193), no muestran cambios. La imagen cistoidea del segmento lingular superior de 14 mm, sin cambios (imagen 151). No se observa derrame pleural. Pericardio sin alteraciones. Grandes vasos mediastínicos de trayecto y calibre normales. Corazón de tamaño normal. No se identifica adenopatías mediastínicas mayores de 10 mm. Esqueleto torácico sin lesiones traumáticas ni infiltrativas evidentes. Reservorio de quimioterapia en región pectoral derecha con catéter con extremo distal en vena cava superior.
Impresión: Han aparecido nuevos nódulos pulmonares bilaterales, compatibles con metástasis, con uno de ellos en el segmento apicoposterior de lóbulo superior izquierdo y marginado por vidrio esmerilado, sugerente de pequeño foco de hemorragia. Nódulos sólidos descritos en examen previo, estables.